TC de tórax

Descripción de hallazgos:
Árbol traqueo-bronquial principal permeable. No se observa focos de condensación ni nódulos pulmonares mayores de 5mm. Actualmente no se observan las opacidades en vidrio esmerilado de lóbulos inferiores visible en tomografía computada previa. No se observa derrame pleural. Superficies pleurales y pericardio sin alteraciones. No se observa derrame pleural ni derrame pericardico significativo. Corazón de tamaño normal. Cambios post quirúrgicos, con clips quirúrgicos en mediastino anterior, aorta ascendente actualmente de calibre normal, mide 35 mm, con material denso en su pared, sugerente de material protésico y prótesis en la válvula aórtica. Corazón de tamaño conservado. Grandes vasos mediastínicos de trayecto y calibre normales. El tronco de la arteria pulmonar mide 29 mm. No se identifican defectos de llene en el árbol arterial bronquial, sugerentes de trombos. No se observan linfonodos mediastínicos aumentados de tamaño. Alambres de cerclaje esternal continuos, sin contacto con el pericardio.

Impresión diagnóstica:
Cambios post quirúrgicos de la aorta ascendente proximal y recambio valvular aórtico, sin signos de complicación.